TC de tórax

Descripción de hallazgos:
Tráquea y bronquios principales permeables. Foco de condensación excavado de 5,6 x 5 x 5,3 mm en el segmento superior del lóbulo superior derecho, de pared gruesa e irregular, asociado a numerosos nódulos satélites agrupados de distribución centrolobulillar. En el lóbulo medio, segmento superior del lóbulo inferior derecho y segmento posterior del lóbulo inferior izquierdo se observan cúmulos de nódulos con distribución que recuerda el signo del halo reverso. En el segmento lingular se observa otro grupo de nódulos que sigue el trayecto de las estructuras broncovasculares subsegmentarias. En varias zonas los nódulos tienen morfología de árbol en brote. Quiste pulmonar aislado del segmento basal posterior del lóbulo inferior derecho No se observa derrame pleural. Corazón aumentado de tamaño a expensas del ventrículo derecho. Pericardio fino. Grandes vasos mediastínicos de trayecto y calibre normal. Ganglios hiliares derechos levemente aumentados de tamaño. Fracturas costales consolidadas a derecha (5ª y 7ª - 11ª) y a izquierda (10ª).

Impresión diagnóstica:
Altamente sospechoso de una TBC excavada con diseminación endobronquial.